TC de tórax

Hallazgos:
Vía aérea principal permeable. No se observa focos de condensación. Nódulo en vidrio esmerilado de aproximadamente 11 mm en el segmento apicoposterior de lóbulo superior izquierdo. Otros pequeños nodulillos en vidrio esmerilado de hasta 6 mm bilaterales, inespecíficos. No se observa derrame pleural. Grandes vasos mediastínicos de calibre conservado. No se observa placas de ateroma calcificadas en la aorta. Corazón de tamaño normal. Calcificaciones coronarias. No se observa derrame pericárdico. Linfonodos mediastínicos de tamaño normal. Esqueleto torácico sin lesiones destructivas.

Impresión:
Nódulo vidrio esmerilado del lóbulo superior izquierdo, de naturaleza indeterminada. Se sugiere controlar en 6-12 meses. Ateromatosis coronaria.